TC de tórax
Descripción de hallazgos: Árbol traqueo bronquial principal permeable. Engrosamiento de las paredes bronquiales asociado a imágenes de impactación mucosa bronquial, y focos parenquimatosos de aumento de la densidad en vidrio esmerilado en la língula y lóbulo inferior izquierdo. No se demostró áreas de condensación ni nódulos pulmonares sospechosos. Corazón y vasos del mediastino de calibre y trayecto normal. No observo adenopatías mediastínicas. No hay derrame pleural ni pericárdico.
Impresión diagnóstica: Cambios de aspecto inflamatorio difuso de la vía aérea.